Tomografía computada de tórax

Hallazgos:
Válvula aórtica presenta calcificación moderada de los velos, los diámetros de la raíz aórtica son: Anillo: 29,7 x 21,9 mm. Senos: 38 mm. Unión seno tubular: 24 mm. Diámetro máximo de aorta ascendente 32 mm. La aorta ascendente presenta calcificación severa de su cara anterior en su tercio más craneal, sin calcificaciones significativas en sus dos tercios más caudales. Existe moderada calcificación del arco aórtico y de aorta descendente. Arterias coronarias severamente calcificadas. Corazón aumentado de tamaño, con dilatación de cavidades izquierdas. Orejuela aurícula izquierda permeable. No observo calcificación del anillo valvular mitral, válvula que presenta velos engrosados. Ganglio calcificado en el mediastino sub carinal. Pericardio fino y sin derrame. El arco aórtico tiene calibre normal, origen convencional de los troncos supraaórticos, los cuales presentan ateroma con placas parcialmente calcificadas, adecuada permeabilidad de ambas arterias subclavias sin estenosis significativas. No hay contacto directo entre estructuras cardio vasculares mayores con cara posterior del esternón, existiendo un plano de clivaje adiposo a este nivel. Tráquea y bronquios principales permeables, imágenes retractiles cicatriciales en lóbulo medio, língula y en vértice izquierdo.

Impresión:
Moderada esclerosis calcificada de la válvula aórtica. Ateroma calcificado de la aorta torácica con calcificación severa de su cara anterior en tercio craneal (sitio de canulación) adecuada permeabilidad de ambas arterias subclavias, las cuales son moderadamente tortuosas. Ateromatosis cálcica de coronarias. Dilatación de VI, y aurícula izquierda.